Tomografía computada de tórax

Antecedentes clínicos:
Bronquiectasias en el lóbulo superior derecho. Limitación crónica al flujo aéreo en estudio.

Descripción de hallazgos:
Bronquiectasias en el segmento posterior del lóbulo superior derecho en relación a una cicatriz a este nivel. Ha disminuido la ocupación por secreciones a este nivel. En el resto del árbol bronquial no se observa dilatación. No se identifican focos de condensación ni nódulos mayores de 5 mm. Superficies pleurales normales. Aorta de trayecto y calibre conservado. Arteria pulmonar de calibre normal. Corazón normal. Linfonodos hiliares y mediastínicos sin alteraciones. Esófago de grosor conservado. Estructura ósea sin lesiones destructivas. Cambios degenerativos de columna. Esteatosis hepática difusa.

Impresión:
Bronquiectasias en el lóbulo superior derecho. No se observan otros cambios.